Tomografía computada de tórax

Hallazgos:
Tráquea y bronquios principales permeables. No se observan condensaciones pulmonares. Nódulo espiculado con broncograma aéreo de 11 mm en el segmento superior del LII (imagen 151), no presenta cambios significativos respecto a estudio precedente, pero al comparar con estudios anteriores desde año 2013 presenta un lento crecimiento progresivo. Se observan algunos nódulos de hasta 3mm (imágenes 88, 179, 198 ) sin cambios respecto a examen previo. Ya no se observan las opacidades nodulares en vidrio esmerilado del lóbulo superior derecho (imagen 68 del examen de octubre del 2016). Pleura y pericardio sin alteraciones. Corazón de tamaño normal. Grandes vasos mediastínicos de trayecto y calibre normales. Persisten los linfonodos mediastínicos, el mayor paratraqueal izquierdo mide hasta 10 mm. Esqueleto torácico sin lesiones óseas destructivas. Reservorio de quimioterapia en región pectoral derecha con catéter venoso cuyo extremo distal se ubica aurícula derecha.

Impresión:
Nódulo espiculado del lóbulo inferior izquierdo que muestra lento crecimiento progresivo desde año 2013, sugerente de una lesión neoplásica primaria. Estabilidad de otros pequeños nódulos pulmonares. Persistencia de los linfonodos mediastínicos, de tamaño limite normal.